Tomografía computada de tórax

Hallazgos:
Árbol traqueo-bronquial principal permeable. Pulmones bien insuflados, sin imágenes de condensación. Pequeños nódulos pulmonares calcificados de aspecto benigno. Nódulo subpleural de 5 mm en el segmento posterior del LSD, Enfisema centrilobulillar en ambos lóbulos superiores. Bula subpleural apical derecha de 10 mm. No se observa derrame pleural. Grandes vasos mediastínicos de trayecto y calibre conservados. Ateromatosis cálcica aórtica, de troncos arteriales supraaórticos y de arterias coronarias. Corazón de tamaño normal. Linfonodos mediastínicos de tamaño conservado. Esqueleto torácico sin lesiones.

Impresión:
Pequeño nodulo pulmonar de naturaleza indeterminada en el lóbulo superior derecho. Enfisema centrilobulillar. Ateromatosis cálcica aórtica, de troncos arteriales supraaórticos y de arterias coronarias.